TOMOGRAFÍA COMPUTADA DE TÓRAX
HALLAZGOS: Vía aérea central principal permeable. Persisten nódulos en vidrio esmerilado en ambos lóbulos superiores de 5 mm (imágenes 128 y 78), que no han variado de tamaño respecto del control previo. Los nódulos sólidos parcialmente calcificados de hasta 4 mm en segmentos basal lateral del lóbulo inferior derecho (imagen 243) y en el lóbulo superior izquierdo (imagen 134), permanecen sin cambios. No se han agregado nuevos nódulos pulmonares de aspecto sospechoso. No se observan imágenes de condensación. Superficies pleurales y pericardio sin alteraciones. Corazón de tamaño normal. Grandes vasos mediastínicos de calibre y trayecto conservados. No se observan adenopatías en mediastino ni axilares. No se identifican lesiones óseas destructivas evidentes
IMPRESIÓN DIAGNÓSTICA: Nódulos pulmonares sólidos y subsólidos, estables.